TC de tórax
Hallazgos: Tubo endotraqueal en intimo contacto con la carina. Bronquios principales permeables. Cuff de tubo endotraqueal en el extremo más distal de la tráquea en contacto directo con zona de solución de continuidad de su pared posterior . No es posible precisar con este método la progresión del proceso de cicatrización. Disminución importante del neumomediastino y del enfisema de partes blandas con respecto a estudio previo. No se identifica neumotórax. No se observa derrame pleural. Extensas opacidades parchadas difusas en vidrio esmerilado,. las condensaciones descritas en estudio previo han disminuido considerablemente. Corazón de tamaño normal. Pericardio sin alteraciones. Esófago con sonda enteral avanzada hacia el abdomen. Grandes vasos del mediastino permeables de calibre normal. No se observa linfonodos mediastínicos aumentados de tamaño. No se observa lesión ósea destructiva del esqueleto torácico.
Impresión: Significativa disminución del neumomediastino y el enfisema de partes blandas de la pared torácica. Defecto de la porción membranosa de la tráquea distal. Extensas opacidades en vidrio esmerilado de menor cuantía que en estudio previo y resolución casi completa de condensaciones vista en examen anterior.